Tomografía computada de tórax
Hallazgos: Árbol tráqueo-bronquial principal permeable. Pulmones con adecuada insuflación. No se observa focos de condensación. En los segmentos apical, posterior y segmento lateral del lóbulo medio se observa 3 nódulos sólidos de 2 mm (Imagen 49, 57 y 106). No se observa otros nódulos. Superficies pleurales y pericardio sin alteraciones. Corazón de tamaño normal. Grandes vasos mediastínicos de calibre y trayecto conservados. No se observa linfonodos mediastínicos de tamaño mayor a 10 mm. Esqueleto torácico sin evidencia de lesiones líticas ni infiltrativas.
Impresión: Examen sin evidencias de compromiso secundario. Nódulos pulmonares, inespecíficos.